INFORME DE TC DE TÓRAX

DESCRIPCIÓN DE HALLAZGOS:
Árbol traqueo bronquial principal permeable. No se observan imágenes de condensación ni nódulos mayores de 4 mm. Opacidades en vidrio esmerilado, asociado a bronquioloectasias por tracción y atelectasia subsegmentarias en ambas bases, sin cambios. Superficies pleurales y pericardio sin alteraciones. No se observa derrame. Corazón de tamaño normal. Grandes vasos mediastínicos de calibre y trayecto conservado. El tronco de la arteria pulmonar mide 21 mm. No se observan linfonodos mediastínicos, axilares ni supraclaviculares mayores de 10 mm. Persiste aumento de tamaño del timo en mediastino anterior, sin cambios. Catéter reservorio en región supraclavicular izquierda, con extremo distal en vena cava superior. No se observan lesiones óseas destructivas.

IMPRESIÓN:
Sin evidencias de diseminación intratorácica. Resto sin cambios significativos respecto a estudio previo.